Tomografía computada de tórax

Descripción de hallazgos:
Adecuado contraste de arteria pulmonar y sus ramas principales. No se observa defectos de llene endoluminales sugerentes de trombos. El tronco de la arteria pulmonar mide 25 mm. Cámaras cardíacas de tamaño normal, con relación VD - VI menor a 1. Aorta torácica de trayecto y calibre normales. Árbol tráqueo-bronquial principal permeable. No se observa imágenes de condensación. Sutiles bandas atelectásicas en segmentos basales derechos. No se identifica derrame pleural. Algunos linfonodos periesofágicos de hasta 6 mm. Catéter venoso central derecho con extremo distal en vena cava superior. Imágenes densas en la vesícula biliar que pueden corresponder a cálculos.

Impresión:
Examen sin evidencias de tromboembolismo pulmonar.